TC de tórax

Hallazgos:
Árbol traqueobronquial principal permeable. No se observa focos de condensación. Pequeño nódulo calcificado en el segmento anterior del LSD, de carácter benigno. No se observa nódulos pulmonares de aspecto sospechoso. Sin derrame pleural ni engrosamientos pleurales. Grandes vasos mediastínicos de trayecto y calibre habitual. Corazón de tamaño normal, sin derrame pericárdico. No se observan linfonodos mediastínicos aumentados de tamaño. Esqueleto óseo sin lesiones de aspecto agresivo. Pequeña hernia hiatal por deslizamiento y pequeñas hernias diafragmáticas posteriores con contenido adiposo.

Impresión:
Examen sin evidencia de diseminación secundaria de primario conocido.